Informe de TC de tórax
Hallazgos: Árbol traqueo-bronquial principal permeable. No se observan focos de condensación ni noódulos sospechosos. Banda de origen cicatricial o atelectásico en el segmento basal posterior del lóbulo inferior izquierdo. Atelectasias subsegmentarias bibasales. Leve derrame pleural derecho. Corazón de tamaño normal. No se observa derrame pericárdico. Grandes vasos mediastínicos de trayecto y calibre normales. Adenopatía mediastínicas subaórticas de 11 mm e hiliares izquierdas de hasta 22 mm. Adenopatía cervical en cadena yugular izquierda de 16 mm. Esqueleto torácico sin lesiones traumáticas ni infiltrativas evidentes.
Impresión diagnóstica: Adenopatías hiliares izquierdas y mediastínicas. Adenopatía cervical inferior izquierda. Leve derrame pleural derecho. Atelectasias subsegmentarias bibasales.